Descripción de hallazgos:
Tráquea permeable con algunos divertículos pequeños. Desviación del mediastino a izquierda por disminución significativa de volumen del pulmón izquierdo. A derecha: atelectasia total del lóbulo superior derecho. Atelectasia de lóbulo medio y gran parte del lóbulo inferior de aspecto cicatricial con bronquiectasias en su espesor. Solo parte del segmento basal anterior y lateral impresionan permeables y expandidos. Opacidades reticulares y áreas de vidrio esmerilado probablemente por zonas pulmonares hipoventiladas. Todos estos hallazgos son compatibles con cambios fibróticos. A izquierda: El bronquio del segmento lingular inferior se observa de menor calibre, asociado a parénquima adyacente disminuido de volumen y con cambios cicatriciales. El resto del árbol bronquial principal se observa permeable. Lóbulo superior e inferior hiperinsuflados en forma compensatoria. Grandes vasos mediastínicos de trayecto y calibre normal. No se observan de condensación ni nódulos. No se observa derrame pleural. Linfonodo subcarinal de 12 mm de diámetro menor. Corazón de tamaño normal. Hernia hiatal por deslizamiento. Cambios quirúrgicos en la mama derecha.

Impresión:
Atelectasia cicatricial de gran parte del pulmón derecho asociado a bronquiectasias. Hiperinsuflación compensatoria izquierda. Hernia hiatal.